Tomografía computada de tórax
Descripción de hallazgos: Disminución significativa del derrame pleural derecho en concordancia con un catéter de drenaje en la región basal. Ha aumentado el derrame pleural izquierdo. Grandes vasos y corazón sin cambios. Linfonodos hiliares y mediastínicos en límites normales. Traquea y bronquios permeables. Enfisema pulmonar. Condensación atelectásica en ambos pulmones asociado al derrame., mayor a izquierda.